Descripción de hallazgos: Se logra adecuado contraste de las arterias pulmonares y sus ramas. Se observa un defecto de llene sugerente de trombo en la arteria del segmento anterior del lóbulo superior derecho. No se observan áreas de infarto asociadas. No se observa dilatación de arterias bronquiales ni de la arteria pulmonar. Relación VD/VI menor a 1. Árbol tráqueo-bronquial principal permeable. Grandes vasos mediastínicos de trayecto y calibre normal. Pulmones bien insuflados, sin imágenes de condensación ni nódulos. No se observa derrame pleural. No se observa linfonodos mediastínicos aumentados de tamaño. Corazón de tamaño normal.
Impresión: Tromboembolismo pulmonar del segmento descrito, sin signos de sobrecarga del ventrículo derecho.